Hallazgos: Cáncer de colon en seguimiento, se compara con tomografía de diciembre de 1019. Hallazgos. Vía aérea principal permeable. Secreciones en el lumen de la tráquea. No se observa focos de condensación ni nódulos pulmonares. Leve enfisema pulmonar paraseptal. Discreto engrosamiento septal pulmonar periférico bibasal anterior, sin cambios, inespecífico. No se identifica derrame pleural. Grandes vasos mediastínicos permeables. No hay representación de la vena yugular interna derecha en relación al trayecto del catéter de quimioterapia, cuyo reservorio está subcutáneo torácico anterior derecho y extremo distal en vena cava superior. La vena yugular interna izquierda también es pequeña pero de la confluencia y presenta una dudosa imagen hipodensa adherida a la pared, que puede corresponder a un trombo residual. Placas de ateroma parietales parcialmente calcificadas aórticas. Corazón de tamaño normal. Pequeña calcificación en la arteria coronaria DA. Hernia hiatal por deslizamiento. No se observaron adenopatías. Pequeño nódulo hipodenso tiroideo izquierdo. Sin lesiones óseas de carácter agresivo.
Impresión: Sin evidencia de diseminación torácica. Signos de trombosis venosa crónica yugular interna derecha. Hernia hiatal. Ateromatosisaortocoronaria. Nódulo tiroideo izquierdo. Enfisema pulmonar.